TC de tórax

Descripción de hallazgos:
Árbol tráqueo-bronquial principal permeable. Grandes vasos mediastínicos de trayecto y calibre normal. Ateromatosis cálcica de aorta y ramas principales. Pulmones bien insuflados, sin imágenes de condensación. Banda atelectásica basal izquierda. Numerosos nódulos en vidrio esmerilado basales posteriores bilaterales de hasta 7mm con patrón de árbol en brote. No se observa derrame pleural. No se observa linfonodos mediastínicos aumentados de tamaño. Corazón de tamaño normal. Fibrosis periosteofito basal derecha. Espondilosis dorsal. Lesiones calcificadas hepáticas.

Impresión:
Nódulos en vidrio esmerilado bibasales sugerentes de bronquiolitis infecciosa. Ateromatosis cálcica aórtica y de sus ramas principales.